TC de tórax
Descripción de hallazgos: Tráquea y bronquios principales permeables, de calibre normal. Neumotórax bilateral leve. No se identifican focos de condensación, nódulos ni derrame pleural. Neumomediastino severo con extensión al retroperitoneo . No se observa linfonodos mediastínicos mayores de 10 mm. Corazón de tamaño normal. Leve derrame pericárdico. Grandes vasos mediastínicos de trayecto y calibre normal. Aparente solución de continuidad parietal del aspecto anterior del tercio inferior del esófago (a 24 cm de la unión gastroesofágica). Esqueleto torácico sin lesiones infiltrativas ni traumáticas evidentes. Severo enfisema del tejido subcutáneo cérvico torácico.
Impresión diagnóstica: Aparente solución de continuidad parietal del tercio inferior del esófago asociado a neumomediastino severo, neumotórax leve bilateral y enfisema del tejido subcutáneo cervicotorácico.